Informe de TC de tórax

Descripción de hallazgos:
Arbol tráqueo bronquial principal permeable. En el lóbulo superior derecho se encuentra un área de relleno alveolar relativamente bien delimitada, con angiograma y broncograma mucoso, que compromete el vértice del lóbulo superior derecho, opacidades en vidrio esmerilado en el segmento anterior de este mismo lóbulo, condensación periferica con pequeña cavitación central en el segmento superior del lóbulo inferior derecho. En el campo pulmonar izquierdo hay pequeño foco de condensación del segmento ápico posterior del lóbulo superior y atelectasia pasiva gravitatorio dependiente en lóbulo inferior. Derrame pleural bilateral moderado a derecha y leve a izquierda, no se encontró realces en las hojas pleurales. No se encontró adenopatías mediastínicas. Tronco de la arteria pulmonar de calibre en límite alto (2.9 cm.). Cardiomegalia difusa. Calcificaciones coronarias. Aorta torácica de calibre conservado, con calcificaciones parietales.

Impresión:
Focos de condensación en lóbulo superior derecho, se sugiere controlar dado que el más apical se presenta como una lesión muy delimitada, plantea diagnóstico diferencial con masa pulmonar. Pequeño foco cavitado de condensación del segmento superior del lóbulo inferior derecho. Derrame bilateral. Ateromatosis aorto-coronaria. Cardiomegalia.